Informe de TC de tórax
Descripción de hallazgos: Árbol traqueo bronquial principal permeable. Atelectasias subsegmentarias en lobuelo medio y língula. No se observan imágenes de condensación ni nódulos mayores de 3 mm. Corazón de tamaño normal. Vasos mediastínicos de trayecto y calibre normales. Calcificaciones en arterias coronarias. Linfonodo periaórtico a derecha de 5 mm (imagen 118) sin variación, periaórtico a izquierda de 7 mm (imagen 148) que medía 8 mm y yugular izquierda de 7 mm en su diámetro menor (imagen 15), que media 8 mm. Las restantes adenopatías periaorticas no target han disminuido significativamente de tamaño. Esqueleto torácico sin lesiones. Pequeña imagen nodular tiroidea izquierda de 9 mm. Pequeñas hernias diafragmáticas posteriores con contenido adiposo, sin signos de complicación.
Impresión diagnóstica: Linfonodos mediastinicos sin cambios significativos de tamaño. INFORME PACIENTE PROTOCOLO SEGÚN RECIST V 1.1 LESIONES TARGET Nº Órgano Subsitio Medidas (mm) 1 Ganglio Cervical inferior izquierdo (yugular) 7 2 Ganglio Mediastino posterior (periaórtico izquierdo) 7 Sumatoria Total 14 LESIONES NO TARGET Nº Órgano Subsitio 1 mediastino periaorticas presentes LESIONES NUEVAS Nº Órgano Subsitio Medidas (mm) 1 NO NO